INFORME DE TC DE TÓRAX
DESCRIPCIÓN DE HALLAZGOS: Árbol traqueobronquial principal permeable. Engrosamiento difuso de las paredes bronquiales. Retículo periférico de predominio basal asociado a bronquiolectasias. Enfisema centrolobulillar y paraseptal leve. Nódulo sólido de 5 mm en el segmento superior de la língula (Imagen 42). Nódulo sólido de 5 mm en el segmento basal lateral del LII (Imagen 67). Pequeñas imágenes de impactación mucosa bronquial y nódulos calcificados. No se aprecia derrame pleural. Corazón de tamaño normal. Stent en arteria coronaria descendente anterior. Calcificaciones coronarias. Pericardio sin alteraciones. Grandes vasos mediastínicos de trayecto y calibre normales. La aorta torácica de calibre normal, presenta calcificación leve de la cara posterior del segmento ascendente tubular, moderada del arco, y leve del segmento descendente. No observo contacto directo de grandes vasos o corazón con la cara posterior del esternón. No se observa linfonodos mediastínicos aumentados de tamaño. No se aprecia lesiones óseas traumáticas ni destructivas.
IMPRESIÓN: Enfermedad pulmonar intersticial fibrosante, con patrón tomográfico de posible UIP, asociado a leve enfisema pulmonar. Nódulos pulmonares de naturaleza indeterminada. Ateromatosis aortocoronaria. Stent en ADA.